Informe de TC de tórax
Hallazgos: Árbol traqueo-bronquial principal permeable. Compromiso pulmonar de similar extensión que en estudio previo, que predomina en los lóbulos inferiores, y en menor medida en la periferia de lóbulo medio, língula y lóbulos superiores, actualmente con menor densidad de las áreas de ocupación del espacio aéreo, predominando en vidrio esmerilado. Bandas cicatriciales con bronquiectasias en los lóbulos superiores, sin cambios. Superficies pleurales y pericardio sin alteraciones. Derrame pleural laminar bilateral, de menor cuantía en estudio previo. Grandes vasos mediastínicos de calibre trayecto normales. Ateromatosis cálcica aórtica, coronaria y de los vasos supraaórticos. Corazón de tamaño normal. No se observan linfonodos mediastínicos aumentado de tamaño. No se identifican lesiones traumáticas ni destructivas en esqueleto torácico. Lesión de aspecto quístico renal derecha de 40 mm, sin cambios.
Impresión: Menor densidad del compromiso pulmonar bilateral, de similar extensión. Mínimo derrame pleural bilateral, de menor cuantía. Resto del estudio sin cambios significativos.